Descripción de hallazgos: Árbol traque-obronquial principal permeable. Bronquiectasias por tracción de predominio en los lóbulos inferiores. No se identifican focos de condensación ni nódulos de carácter sospechoso. Finas bandas atelectásicas subsegmentarias en ambos lóbulos inferiores, mayor derecha, lóbulo medio y língula. No se observa derrame pleural ni neumotórax. Pericardio sin alteraciones. Corazón de tamaño normal. Grandes vasos mediastínicos de calibre y trayecto normales. Placas de ateromas calcificadas en la aorta, origen de los vasos supraaórticos y en las arterias coronarias. No se identifica linfonodos mediastínicos mayores de 10 mm. Fracturas en el aspecto posterior desde el 6°, 7° y 9° arcos costales derechos. No se observan otras lesiones traumáticas ni infiltrativas. Calcificaciones en la mama derecha. Hígado presenta cambios morfológicos de daño hepático crónico caracterizado por nodularidad de los bordes, leve aumento del tamaño del lóbulo caudado y discreta disminución del tamaño del LHI. Vesícula moderadamente distendida, con cálculos calcificados.
Impresión diagnóstica: Fracturas en el aspecto posterior desde el sexto al noveno arco costal derecho. Ateromatosis aorto-coronaria. Daño hepático crónico. Colecistolitiasis.